TC de tórax

Hallazgos:
Se obtiene contraste adecuado de la arteria pulmonar hasta ramas segmentarias. No se identifica defecto de llene sugerente de trombo. Tronco de la arteria pulmonar de calibre normal. Leve dilatación del VI. Ventrículo derecho de tamaño normal. Aorta de trayecto y calibre normales. Abundantes placas calcificadas en sus paredes. Calcificaciones en arterias coronarias. No se observa foco de condensación pulmonar. No se observa derrame pleural. Tenues densidades periféricas por hipoventilación en ambas bases pulmonares.

Impresión:
Sin evidencia de tromboembolía pulmonar.